TOMOGRAFÍA COMPUTADA DE TÓRAX
HALLAZGOS: Árbol traqueobronquial principal permeable. Parénquima pulmonar adecuadamente insuflados, no observo imágenes de condensación ni nódulos pulmonares sospechosos. Opacidad hipo ventilatoria basal, que se revierte al adquirir en prono. Superficies pleurales, pericardio sin alteración. Corazón y grandes vasos mediastino de calibre y configuración normales. No hay adenopatías hiliares ni mediastínicas.
IMPRESIÓN: Sin evidencia de diseminación torácica.